Tomografía computada de tórax

Hallazgos:
La masa paratraqueal derecha ha disminuido de tamaño, actualmente tiene un diámetro menor de 20 mm, versus 38 mm en estudio precedente. Respecto a la masa supraclavicular derecha , ya no es visible. No se observan nuevas lesiones mediastínicas ni supraclaviculares. Aorta, arteria pulmonar de calibre normal, ramas proximales de arteria pulmonar permeables. Persiste la significativa elevación del hemidiafragma derecho, con desplazamiento del corazón hacia hemitórax izquierdo. Determina atelectasia pasiva compresiva de segmentos basales del lóbulo inferior, y segmento lateral del lóbulo medio. Tráquea y vía aérea central permeables. No se demostró derrames pleural ni pericárdico. No observo lesiones óseas destructivas. Reservorio subcutáneo de la pared torácica infraclavicular derecha, extremo distal del catéter en la región basal del VD.

Impresión diagnóstica:
Significativa disminución de tamaño de masa mediastínica. No hay aparición de lesiones nuevas. Signos de parálisis diafragmática derecha con atelectasia pasiva asociada, sin cambios.